TOMOGRAFÍA COMPUTADA DE TÓRAX
HALLAZGOS: Árbol traqueo-bronquial principal permeable. Engrosamiento de las paredes de los bronquios principales y fenómenos de impactación mucosa de la vía aérea distal. Sin imágenes de condensaciones. Algunos nódulos pulmonares bilaterales de predominio periférico, que comprometen los lóbulos superiores, de contornos irregulares, de hasta 10 mm, varios cavitados, sin cambios significativos en tamaño, que, sin embargo, que impresiona haber disminuido de cuantía respecto a examen de 2016. Moderado enfisema centrolobulillar y quistes pulmonares, mayores en los lóbulos superiores, de tamaño, número y distribución similar a estudio previo. Engrosamiento pleural apical bilateral. No se observa derrame pleural. Superficie pericárdica sin alteraciones. Corazón de tamaño normal. Grandes vasos mediastínicos de calibre y trayecto normales. Leve ateromatosis aórtica calcificada. No se observa linfonodos mediastínicos aumentados de tamaño. Esqueleto torácico sin lesiones infiltrativas ni destructivas. Signos de tiroidectomía izquierda, con pequeños nódulos hipodensos en el lóbulo derecho remanente. Pequeñas hernias diafragmáticas posteriores con contenido adiposo, mayor a derecha.
IMPRESIÓN: Compatible con histiocitosis de células de Langerhans, con leve disminución del compromiso pulmonar respecto de 2016. Enfisema pulmonar. Ateromatosis aórtica. Signos de tiroidectomía parcial izquierda.